TC de tórax
Hallazgos: Vía aérea principal permeable, de paredes engrosadas. Atelectasias subsegmentarias difusas bilaterales. Imágenes de reticulo intralobulillar, con algunas bronquiolectasias por tracción, de distribución peribroncovasculares y periférica. No se observa panalización ni gradiente apicobasal. No se observa imágenes de condensación. Nódulo sólido de 4.5 mm en el segmento posterior del LSD (imagen 53). Superficies pleurales y pericardio sin alteraciones. Corazón de tamaño normal. Calcificaciones coronarias y en el plano valvular aortico. Aorta y arteria pulmonar de calibre normal. Placas parietales calcificadas aorticas y de vasos supra-aorticos. Adenopatías mediastínicas paratraqueales inferiores derechas y subaorticas de hasta 12 mm. Adenopatías retrocrurales de hasta 12 mm. Aumento del número de linfonodos axilares bilaterales, no mayores de 12 mm. Esqueleto torácico sin lesiones traumáticas ni infiltrativas evidentes. Adenopatias del ligamento gastrohepatico, del hilio hepático y para-aorticas izquierdas de hasta 12 mm de diámetro mayor.
Impresión: Enfermedad pulmonar difusa fibrosante, patrón inconsistente con UIP. Nódulo pulmonar derecho, de naturaleza indeterminada. Ateromatosis calcica aorto-coronaria, de vasos supra-aorticos y del plano valvular aortico. Adenopatias mediastinicas, retrocrurales, del ligamento gastrohepático, hilio hepático y retroperitoneales, asociado a aumento del número de linfonodos axilares, hallazgo inespecifico.